INFORME DE TC DE TÓRAX
HALLAZGOS: Examen técnicamente adecuado, con buena opacificación de la arteria pulmonar y sus ramas. Defecto de llene de la arteria del segmento anterior del lóbulo superior derecho. No se identifican otros defectos de llene del árbol arterial pulmonar compatible con trombos. El tronco de la arteria pulmonar mide 30 mm. Cavidades cardíacas de tamaño conservado, con relación VD/ VI menor a 1. Grandes vasos mediastínicos de trayecto calibre normal. Algunas calcificaciones parietales en el arco aórtico. No se identifican linfonodos mediastínicos ni hiliares mayores de 10 mm. Superficie pleural y pericárdica sin alteraciones evidentes. Tráquea y bronquios principales permeables. Bandas atelectásicas bibasales. No se observan focos de condensación pulmonar. Nódulo pulmonar del segmento basal posterior del lóbulo inferior izquierdo de 5 mm, con imágenes sugerentes de calcificación y áreas de menor densidad que puede ser reflejar contenido adiposo. (imagen 263). Secuelas de fracturas costales en los arcos posteriores derechos de T9 y T10. Cambios degenerativos de la columna dorsal.
IMPRESIÓN: Tromboembolismo pulmonar segmentario derecho de aspecto agudo, sin signos de sobrecarga en VD. Bandas atelectásicas bibasales. Nódulo pulmonar del lóbulo inferior izquierdo, de aspecto inespecífico. Puede corresponder a un hamartoma pulmonar. Secuelas de fracturas costales en arcos posteriores derechos.